TC de tórax

Antecedentes:
CA de próstata. Control. Se cuenta con tomografía de julio de 1015 para comparar.

Hallazgos:
Tráquea y bronquios permeables, de calibre conservado. No se observan focos de condensación ni nódulos sospechosos. Superficies pleurales normales. Aorta torácica de trayecto y calibre conservado. Arteria pulmonar de tamaño límite normal superior. Corazón con prominencia del VI. No se observan adenopatías hiliares o mediastínicas. Linfonodos cervicales inferiores y axilares normales. Estructura ósea sin lesiones. Moderada distensión con líquido de la bursa subescapular derecha.

Impresión:
Examen sin hallazgos sugerentes de diseminación de su enfermedad en el tórax. Signos de bursitis subescapular derecha.